Tomografía computada de tórax

Descripción de hallazgos:
Árbol tráqueo-bronquial principal permeable. Pulmones bien insuflados, sin imágenes de condensación. No se visualiza nódulo pulmonar mayor de 3 mm en el control actual. No se observa derrame pleural. No se observa linfonodos mediastínicos aumentados de tamaño. Grandes vasos mediastínicos de trayecto y calibre normal. La aorta ascendente mide 28 mm, la descendente mide 22 mm. El tronco de la arteria pulmonar mide 26 mm. Pequeñas calcificación en cayado aórtico. Corazón de tamaño normal.

Impresión:
Mínima ateromatosis aórtica.